INFORME DE TC DE TÓRAX

DESCRIPCIÓN DE HALLAZGOS:
Árbol traqueo-bronquial principal permeable. Pulmones adecuadamente insuflados, sin imágenes de condensación ni derrame pleural Escasas densidades irregulares, nodulares centrolobulillares y lineales periféricas, en ambos pulmones Discreto engrosamiento pleural calcificado en tercio superior derecho Corazón de tamaño normal. Grandes vasos mediastínicos de trayecto y calibre normales. Ateromatosis aortica y de arterias coronarias Se observan linfonodos mediastínicos calcificados subcarinales, hiliares, y paratraqueales derechos Fractura antigua en el arco anterior de la sexta costilla izquierda. Imagen focal ,hipodensa de aspecto quístico de 18 mm en el lóbulo hepatico izquierdo.

IMPRESIÓN:
Escasos elementos de enfermedad pulmonar intersticial de carácter inespecifico. Placa pleural calcificada. Ateromatosis aortica y coronaria